TC de tórax

Descripción de hallazgos:
Examen técnicamente adecuado, con buena opacificación de la arteria pulmonar y sus ramas. No se observan defectos de llene en el árbol arterial pulmonar compatibles con trombos. Tronco de la arteria pulmonar de 29 mm de diámetro. Dilatación del VI con adelgazamiento parietal de predominio septal y apical, con relación VD/VI < 1. Leve derrame pericárdico. Calcificaciones coronarias. Imagen nodular hipodensa rodeada por fina lámina de contraste en región apical del VI. Leve dilatación de la aorta descendente hasta 33 mm. Placas de ateromas parcialmente calcificadas aórticas y en origen de subclavia izquierda. Adenopatía paratraqueal inferior derecha de 10 mm. Nódulo tiroideo izquierdo hipodenso con calcificaciones periféricas de 26 mm. Moderado derrame pleural bilateral, mayor a derecha. Árbol traqueo-bronquial principal permeable. Engrosamiento difuso de las paredes bronquiales. Engrosamiento septal liso bilateral de predominio en lóbulos superiores. Opacidades en vidrio esmerilado, nodulares en lóbulos superiores y parcheadas periféricas en el aspecto posterior de lóbulos inferiores. Atelectasias pasivas parciales de lóbulos inferiores y subsegmentarias en LM y LID. Esqueleto torácico sin lesiones de aspecto agresivo. Cambios degenerativos multisegmentarios de la columna dorsal. Lesiones nodulares exofíticas en polo superior del riñón izquierdo de hasta 35 mm.

Impresión diagnóstica:
Sin evidencia de tromboembolismo pulmonar. Signos de edema pulmonar asociados a moderado derrame pleural bilateral. Adelgazamiento miocárdico septoapical del VI asociado a dilatación, posiblemente en contexto de secuela isquémica. Dudosa imagen nodular apical, se sugiere descartar trombo intracavitario. Leve derrame pericárdico. Pequeña adenopatía paratraqueal, inespecífica. Leve dilatación de la aorta descendente. Ateromatosis aortocoronaria y supraaórtica. Nódulo tiroideo izquierdo. Lesiones exofíticas renales izquierdas parcialmente caracterizables en este estudio.